TC de tórax

Descripción de hallazgos:
Árbol tráqueo bronquial principal permeable. Significativa progresión de los signos de enfermedad pulmonar intersticial, caracterizado por mayor extensión del retículo subpleural asociado a vidrio esmerilado y de las bronquiectasias por tracción con predominio en campo pulmonar izquierdo y en lóbulos inferiores. También se observa aumento de los elementos de panalización, particularmente a izquierda. No se identifican focos de condensación. Granulomas calcificados. No se observa derrame pleural ni pericárdico. Corazón aumentado de tamaño, a expensas cavidades derechas. Calcificaciones en vasos coronarios. Dilatación de la aorta ascendente, con un calibre máximo de 41 mm. Placas cálcicas aórticas y en vasos supraaórticos. El tronco de la arteria pulmonar mide 31 mm. No se observan linfonodos mediastínicos mayores de 10 mm. Algunos linfonodos calcificados. Esqueleto torácico sin lesiones infiltrativas evidentes. Cambios degenerativos de la columna torácica.

Impresión:
Los hallazgos descritos sugieren significativa progresión de la enfermedad intersticial pulmonar difusa, con patrón UIP. El compromiso en vidrio esmerilado puede corresponder a exacerbación de su enfermedad de base o por compromiso infeccioso sobreagregado. Hallazgos sugerentes de hipertensión pulmonar. Aneurisma de la aorta de ascendente, ateromatosis aorto-coronaria y de vasos supraaórticos.